TC de tórax
Antecedentes clínicos: Granulomatosis con poliangeitis. Vasculitis de aorta ascendente. Control. Se cuenta con tomografías previas del año 2016 para comparar.
Hallazgos: Artefactos de movimiento que limitan parcialmente la evaluación. En los cortes sin contraste ha disminuido la hiperdensidad de la aorta ascendente. Luego del uso de contraste endovenoso observan artefactos de movimiento en la pared aórtica, sin embargo se observa resolución del engrosamiento parietal visualizado previamente. Cayado aórtico y aorta descendente de de aspecto tomográfico normal. Troncos supraaórticos permeables de calibre conservado, sin engrosamientos parietales o estenosis. Arteria pulmonar y corazón sin variaciones. Leve cantidad líquido pericárdico. En el mediastino anterior retroesternal, persiste un nódulo captante de medio de contraste de similar tamaño y densidad que en estudios anteriores. Tráquea y bronquios permeables, sin engrosamientos parietales. No se observan focos de condensación ni nódulos. Superficies pleurales normales, sin derrame.
Impresión: Resolución del compromiso inflamatorio de la pared aórtica al comparar con estudios previos. Nódulo mediastínico sin variaciones.